Tomografía computada de tórax
Descripción de hallazgos: Los pequeños nódulos subpleurales del lóbulo inferior derecho han disminuido de tamaño. No han aparecido otras imágenes nodulares. El árbol tráqueo bronquial principal se observa permeable. No se observa linfonodos mediastínicos aumentados de tamaño. Cámaras cardíacas de tamaño normal. Pequeño foco de condensación lobulillar en el segmento medial del lóbulo medio de naturaleza indeterminada, posiblemente inflamatorio.